TC de tórax
Hallazgos: Moderado relace de arteria pulmonar que permite evaluar hasta ramas segmentarias. Tronco de la arteria pulmonar de calibre normal. No se observan defectos de llene sugerentes de tromboembolismo pulmonar. Aorta de calibre conservado. Corazón de tamaño normal. Tráquea y bronquios principales permeables. Leve neumotórax izquierdo con tubo pleural que ingresa por hipcondrio izquierdo con extremo en espacio pleural apical. Colección hidroaérea ocupando la región anterior y apical del hemotórax derecho, que no esta en relación con tubo de drenaje. Se observa además moderado derrame pleural izquierdo con interfase densa sugerente de pleurodesis, asociado a atelectasia del segmento anterior del lóbulo superior y segmentos basales del lóbulo inferior ipsilateral. Sutura metálica en ápice pulmonar izquierdo. Atelectasias subsegmentarias basales derechas. Persiste compromiso pulmonar difuso, sin variaciones al comparar con Tomografía Computada previa. Pequeño calculo calcificado en vesícula biliar.
Impresión diagnóstica: Examen negativo para tromboembolismo pulmonar. Hidroneumotórax moderado izquierdo con signos de encapsulamiento, asociado a atelectasia parcial de lóbulo inferior y superior ipsilaterales. Signos de apicectomía quirúrgica izquierda. Persiste compromiso pulmonar difuso, sin variaciones. Colelitiasis.